TC de tórax
Hallazgos: Adecuada opacificación de arterias pulmonares. Se identifica defecto de llene en arterias pulmonares del segmento anterior del lóbulo superior derecho, con aspecto de trombo agudo. Árbol tráqueo-bronquial principal permeable. Atelectasias en ambos lóbulos inferiores, de aspecto pasivo. Se identifica además algunos pequeños focos de condensación asociado a atenuación en vidrio esmerilado comprometiendo ambos pulmones especialmente a derecha. Moderado derrame pleural bilateral, mayor a izquierda. Pequeñas linfoadenopatías mediastínicas, peritraqueales y a nivel subcarinal. Grandes vasos mediastínicos de calibre normal. Aorta y arterias subclavias con calcificaciones parietales. Tronco de arteria pulmonar aumentada de calibre, hasta 34mm. Corazón de tamaño normal. No hay signos tomográficos de sobrecarga del ventrículo derecho. Calcificaciones coronarias. Glándula tiroides aumentada de tamaño, con nódulos en su espesor. Pequeña hernia hiatal del fondo gástrico, aparentemente por deslizamiento. Imágenes nodulares en el contorno de ambos riñones, parcialmente visualizadas.
Impresión: Tromboembolismo pulmonar agudo segmentario derecho. Signos de hipertensión pulmonar Moderado derrame pleural bilateral, mayor a izquierda, asociado a atelectasias pulmonares. Los pequeños focos de condensación-vidrio esmerilado descritos podrian ser de origen inflamatorio infeccioso. Ateromatosis cálcica coronaria, aórtica y en subclavias. Imágenes nodulares en el contorno de ambos riñones, que se sugiere caracterizar con tomografía computada de abdomen y pelvis con contraste. Bocio nodular. De estimarse necesario complementar con ecografía tiroídea. Hernia hiatal del fondo gástrico